Informe de TC de tórax
Hallazgos: Reservorio de quimioterapia en pared torácica izquierda, con el extremo del cateter en vena cava superior. Adecuada opacificación del tronco de la arteria pulmonar, que mide 32 mm de diámetro. No se observan defectos de llenado sugerentes de trombos hasta ramas segmentarias. Corazón de tamaño normal, con relación VD/VI menor a 1. Grandes vasos mediastínicos permeables, de calibre normal. Algunas placas ateromatosas aórticas y elongación de la aorta descendente, sin estenosis significativa. No se observan linfonodos mediastínicos aumentados de tamaño. No se identifica derrame pericárdico. Árbol tráqueo-bronquial principal permeable. Bronquiectasias quísticas y varicosas en el segmento superior del lóbulo inferior derecho. Pulmones bien insuflados, sin sombras de condensación ni nódulos. Densidades reticulares y vidrio esmerilado en ambos pulmones, de predominio subpleural y en lóbulos superiores, y algunos quistes pulmonares aislados. No se observa derrame pleural. Lesión hipodensa hepática de 12 mm de aspecto quístico.
Impresión: Examen sin evidencias de TEP. Bronquiectasias varicosas en el segmento superior del lóbulo inferior derecho. Signos sugerentes de enfermedad intersticial difusa ¿toxicidad a drogas?